Informe de TC de tórax

Antecedentes clínicos:
Cáncer escamoso de mejilla izquierda tratado. No se cuenta con tomografías previas.

Descripción de hallazgos:
Vía aérea principal permeable. No se observa focos de condensación ni nódulos pulmonares mayores de 4 mm. Opacidades reticulares pulmonares bibasales de distribución periférica, asociadas a escasas bronquiolectasias por tracción. No se observa derrame pleural. Grandes vasos mediastínicos permeables y de calibre conservado. Corazón de tamaño normal. Linfonodos mediastínicos de tamaño normal. No se observa adenopatías axilares. Linfonodos hiliares derechos de hasta 7 mm el eje menor. Esqueleto torácico sin lesiones destructivas.

Impresión diagnóstica:
Sin evidencia de diseminación de enfermedad de base. Signos de enfermedad pulmonar difusa leve con algunos elementos de fibrosis.